Informe de TC de tórax
Hallazgos: Árbol traqueo-bronquial principal permeable. No se observa imágenes de condensación Nódulos pulmonares en el LSD de 4.4 mm (imagen 68) y 3 mm (imagen 40) En segmento apico posterior del LSI se identifica 3 nódulos, de hasta 8 mm, en forma irregular (imagen 27, 23). En los segmentos basales posteriores y laterales del LID se identifica una alteración de la arquitectura pulmonar caracterizada por bronquiolectasias, reticulado fino, sin panalizacion. No se demuestra derrame pleural. Engrosamiento del plano del hemidiafragma izquierdo, que dados los antecedentes plantea como primera posibilidad infiltración neoplásica. Corazón de tamaño normal, con relación VD/VI > 1. Dilatación de la aorta ascendente hasta 40 mm. No se observan linfonodos mediastínicos aumentados de tamaño. Esqueleto torácico sin lesiones traumáticas ni infiltrativas evidentes. Espondilosis dorsal
Impresión: Nódulos pulmonares de naturaleza indeterminada. Engrosamiento del hemidiafragma izquierdo, que sugiere infiltración neoplásica.